TC DE TÓRAX

HALLAZGOS:
Se obtiene contraste adecuado de la arteria pulmonar y sus ramas hasta nivel segmentario. No se observa defecto de llene sugerente de trombo. Tronco de la arteria pulmonar de calibre normal. Cámaras cardíacas de tamaño normal. Relación VD /VI de menor a 1. Pericardio fino. Se identifican cuatro venas pulmonares, la que drenan normalmente en aurícula izquierda. Arterias bronquiales de calibre normal No se observa foco de condensación pulmonar.

IMPRESIÓN:
Sin evidencias de Tromboembolía pulmonar.